TC de tórax
Hallazgos: Masa de partes blandas en la pared tórácica derecha, de contornos definidos, algo nodulares, de ubicación retropectoral, con epicentro en la región anterior del 4º arco costal, que mide 82 x 50 x 67 mm en sus ejes mayores, con respeto del plano adiposo adyacente al músculo pectoral, se acompaña de destrucción de la 4ª unión condrocostal y reacción perióstica de tipo agresivo en 4ta, 5ª y 6ª costillas ipsilaterales. Esta masa presenta algunas áreas hipodensas sugerentes de necrosis, escaso realce tras la administración del medio de contraste y se extiende al cuadrante inferointerno de la mama derecha y a la pleura del lóbulo superior derecho. Árbol traqueo-bronquial principal permeable. Pulmones sin imágenes de condensación ni nódulos mayores de 4 mm. Corazón de tamaño normal. Pericardio sin alteraciones. Grandes vasos mediastínicos de trayecto y calibre normales. El tronco de la arteria pulmonar mide 22mm de diámetro. No se observan linfonodos mediastínicos ni axilares aumentados de tamaño. Pequeño nódulo de 6 mm en la región inferomedial de la mama derecha, pudiera corresponder a linfonodo.
Impresión: Masa sólida de pared torácica derecha de aspecto agresivo, considerar lesión de origen sarcomatoso. Se sugiere estudio histológico.